TOMOGRAFÍA COMPUTADA DE TÓRAX

HALLAZGOS:
Adecuado contraste de la arteria pulmonar y sus ramas principales. No se observa defectos de llene sugerentes de trombos. El tronco de la arteria pulmonar es de calibre normal, mide 23 mm. Corazón de tamaño normal, con una relación VD - VI menor a 1. Grandes vasos mediastínicos de trayecto y calibre normales. No se observa linfonodos mediastínicos aumentados de tamaño. Pulmones adecuadamente insuflados, sin focos de condensación. No se observa derrame pleural ni neumotórax. Tráquea y bronquios principales permeables.

IMPRESIÓN:
Examen negativo para tromboembolismo pulmonar.